TC DE TÓRAX

HALLAZGOS:
Leve ascenso del hemidiafragma derecho. Tráquea y bronquios principales permeables. Grandes vasos mediastínicos de trayecto y calibre normal. Tronco de la arteria pulmonar mide 27 mm. Extensa consolidación de ubicación periférica, cavitada, con contenido líquido y gas, que compromete el segmento lateral del lóbulo medio y la periferia del lóbulo inferior derecho. Se asocia a vidrio esmerilado y bandas parenquimatosas perilesionales. Pequeño nódulo pulmonar sólido periférico del segmento apicoposterior del lóbulo superior izquierdo de 5 mm y un nódulo periférico cavitado de 7 mm en el segmento superior del lóbulo inferior izquierdo. Derrame pleural laminar derecho. Linfonodos en mediastino aumentados de tamaño, en grupos paratraqueales bilaterales superiores e inferiores, paraesofágicos e hiliares bilaterales de hasta 12 mm. Corazón de tamaño normal. No se observa derrame pericárdico. Esqueleto torácico sin lesiones traumáticas ni destructivas. Lesión esclerótica en plataforma vertebral de L1, de aspecto no agresivo.

IMPRESIÓN:
Extensa condensación abscedada derecha, según lo descrito. Nódulos pulmonares izquierdos periféricos, el mayor de ellos cavitado, sugerentes de embolia sépticas. Adenopatías hiliares y mediastínicas. Derrame pleural laminar derecho.